Informe de TC de tórax

Descripción de hallazgos:
Árbol tráqueo-bronquial principal permeable. Pulmones bien insuflados, sin imágenes de condensación. Pequeños nódulos calcificados bilaterales. Pequeño foco con atenuación en vidrio esmerilado en periferia de LID. No se observa derrame pleural. Grandes vasos mediastínicos de trayecto y calibre normal. No se observa linfonodos mediastínicos aumentados de tamaño. Corazón de tamaño normal.

Impresión:
Examen sin evidencia de diseminación torácica. Pequeño foco con atenuación en vidrio esmerilado en LID, que puede estar en el contexto de cuadro infeccioso. Correlacionar con antecedentes clínicos.